TC de tórax
Hallazgos: Árbol tráqueo bronquial principal permeable. Pulmones adecuadamente insuflados, sin imágenes de condensación ni nódulos pulmonares. Se observan algunas lesiones de aspecto quístico confluente, de distribución periférica predominantemente en lóbulos superiores que impresiona corresponder a enfisema paraseptal. Superficies pleurales y pericardio sin alteraciones. Grandes vasos mediastínicos de trayecto y calibre normales. El tronco de la arteria pulmonar mide hasta 26 mm. Linfonodos mediastínicos aumentados en número y tamaño, principalmente paratraqueales correspondiente a los grupos 4R, 4L, 2L y 2R, a este último nivel alcanzan los 13 mm de diámetro. También existe aumento en el número de linfonodos a nivel de los grupos 7 (subcarinal), 8 (paraesofágicos) y 10 (hiliares). No se observa lesiones óseas de aspecto agresivo en el esqueleto torácico.
Impresión: Control de Ca de próstata en etapa IV, en tratamiento. Aumento en el número y tamaño de linfonodos mediastínicos según lo descrito. Enfisema pulmonar.